Hallazgos: Árbol tráqueo-bronquial principal permeable. Grandes vasos mediastínicos de trayecto y calibre normal. Pulmones bien insuflados, sin sombras de condensación. Nódulo calcificado de 2 mm de diámetro en el segmento superior del lobulo inferior derecho, sin variaciones. Nódulo paracisural de 3 mm de diámetro en el segmento anterior del lobulo superior derecho, sin variaciones. No se observa derrame pleural. No se observa linfonodos mediastínicos aumentados de tamaño. Corazón de tamaño normal.
Impresión: Nódulo pulmonar de naturaleza indeterminada en el lobulo superior derecho, estable en tamaño.